Tomografía computada de tórax
Hallazgos: Árbol tráqueo-bronquial principal permeable. No se observan focos de condensación, derrame pleural ni neumotórax. Nódulo pulmonar sólido de 4 mm en el segmento lateral del LID, nódulos de 3 y 4 mm en el LM y paracisural, sin cambios al comparar con examen previo. Bula subpleural de 42 mm basal derecha, asociado a bandas cicatriciales adyacentes en el lóbulo inferior. Pleura y pericardio sin alteraciones. No se observa linfonodos mediastínicos aumentados de tamaño. Vasos mediastínicos de tamaño normal, la aorta ascendente mide 34 mm y el tronco de la arteria pulmonar mide 23 mm. Corazón de tamaño normal. Nódulo tiroideo izquierdo de 8 mm. Nódulo cortical renal izquierdo sin cambios.
Impresión diagnóstica: Nódulos pulmonares derechos estables.